TC de tórax
Hallazgos: Árbol traqueo bronquial principal permeable. No se observan focos de condensación atelectasia subsegmentarias de ambos lóbulos inferiores. Nodulo mal delimitado subpleural de 4 mm. en LSI (img 57). Superficies pleurales y pericardio sin alteraciones. Grandes vasos mediastínicos de calibre y trayecto conservado. Pequeña placa de ateroma calcificada aórtica. Corazón de tamaño conservado. Algunas calcificaciones en el plano valvular mitral y otras pequeñas calcificaciones a nivel de la raíz aórtica en los senos de Valsalva. Linfonodos mediastínicos de tamaño conservado. Esqueleto torácico sin lesiones traumaticas ni sustitutivas. Cambios degenerativos de columna dorsal. Tiroides aumentada de tamaño, con nódulos hipodensos de hasta 8 mm en el lóbulo derecho.
Impresión: Nódulo pulmonar indeterminado. Mínimo enfisema pulmonar. Leve ateromatosis aórtica. Bocio multinodular.